Hallazgos:
Tráquea y bronquios permeables, de calibre conservado. Leve enfisema paraseptal en los lóbulos superiores, más evidente a derecha. No se observan focos de condensación ni nódulos pulmonares. No se observa derrame pleural. Grandes vasos de trayecto y calibre conservado. Ateroesclerosis aórtica. Corazón de tamaño normal. Pericardio sin alteraciones. Linfonodos hiliares y mediastínicos normales. Glándula tiroides de estructura heterogénea.

Impresión diagnóstica:
Examen sin hallazgos sugerentes de diseminación secundaria en el tórax.